HALLAZGOS: Árbol traqueo-bronquial principal permeable. No se observan imágenes de condensación ni nódulos sospechosos. Atelectasias en segmentos basales y en segmento inferior de la língula. Nódulos calcificados bilaterales de hasta 3 mm, benignos. Enfisema centrolobulillar de predominio en lóbulos superiores. Leve derrame pleural izquierdo. Corazón de tamaño normal con calcificación de la válvula mitral. Pequeña cantidad de líquido pericárdico. Grandes vasos mediastínicos de trayecto y calibre normales. Ateromatosis calcificada coronaria, aórtica y de vasos supraaórticos. No se observan linfonodos mediastínicos aumentados de tamaño. Esqueleto torácico sin lesiones traumáticas o de aspecto agresivo Hernia hiatal mixta con engrosamiento parietal irregular de la unión gastroesofágica. Ascenso del hemidiafragma izquierdo. Catéter venoso central derecho con extremo distal en vena cava superior.
IMPRESIÓN: Atelectasias en base izquierda y língula. Leve derrame pleural izquierdo Enfisema centrilobulillar.